DESCRIPCIÓN DE HALLAZGOS:
Examen técnicamente adecuado, con buena opacificación de la arteria pulmonar y sus ramas. No se observan defectos de llene en el árbol arterial pulmonar compatibles con trombos subsegmentarios bibasales posteriores. Tronco de la arteria pulmonar de 24 mm de diámetro. Corazón de tamaño normal. Ateromatosis cálcica de arterias coronarias. Superficie pericardio sin alteraciones. Linfonodos mediastínicos de tamaño normal, algunos linfonodos calcificados. Derrame pleural bilateral, denso en su aspecto declive, de mayor cuantía respecto a examen previo. Árbol traqueo-bronquial principal permeable. Arterias bronquiales de calibre normal. Divertículo traqueal de 14 mm en relación a la pared posterolateral derecha, sin cambios. Pulmones adecuadamente insuflados, sin imágenes de condensación ni nódulos. Atelectasias subsegmentarias bibasales. Engrosamiento parietal segmentario del tercio inferior del esófago, con contenido denso, compatible con hematoma , de 3.6 x 15 cm de diámetro transverso y longitud ( previamente 4.1 x 17 cm en sus mismos ejes), sin signos de sangrado activo. Aplastamiento vertebral T6 y T8 sin cambios. Cambios degenerativos disco osteofiticos multisegmentarios. Quiste renal izquierdo, de 10 mm de aspecto simple, sin cambios.

IMPRESIÓN:
Hematoma esofágico de menor magnitud que estudio previo, sin signos de sangrado activo. Leve derrame pleural bilateral, de mayor cuantía respecto a examen previo, compatible con hemotórax. Resto del examen sin cambios significativos.